Hallazgos:
Árbol traqueo bronquial principal permeable. No se observan focos de condensación. Nódulo calcificado basal izquierdo, de 2 mm (imagen 165), sin significado patológico. No observo nódulos mayores a 4 mm. No se observan imágenes de condensación. Corazón de tamaño normal. Pericardio sin alteraciones. Grandes vasos mediastínicos de trayecto y calibre conservado. No se observan linfonodos mayores a 10 mm en el mediastino. Esqueleto óseo torácico, sin evidencias de lesiones óseas traumáticas ni destructivas. Bazo aumentado de tamaño, mide hasta 14.8 cm.

Impresión:
Sin hallazgos de significado patológico. Esplenomegalia leve.